Tomografía computada de tórax
Hallazgos: Examen limitado por artefacto de movimiento. Tubo endotraqueal bien posicionado. Tráquea y bronquios fuentes permeables. Bronquio intermedio derecho, impresiona ocupado por contenido hipodenso. Múltiples focos de condensación y algunas en vidrio esmerilado bilaterales que comprometen principalmente el lóbulo inferior derecho y ambos lóbulos superiores, de estos últimos, algunos focos presentan morfología algo nodular. Opacidades parenquimatosas y en banda bilaterales de aspecto atelectásico. Grandes vasos mediastínicos de trayecto y calibre normal. El tronco de la arteria pulmonar mide 28 mm. Placas ateromatosas calcificadas aorto-coronarias y en troncos vasculares supraaórticos. Pericardio sin alteraciones. Derrame pleural laminar bilateral. Corazón de tamaño normal. Linfonodos mediastínicos menores de 10 mm. Secuelas de fracturas de arcos costales izquierdos. Cambios degenerativos de la columna dorsal. Catéter venoso central derecho con extremo distal en vena cava superior. Sonda enteral con el extremo infradiafragmático.
Impresión diagnóstica: Focos de condensación y en vidrio esmerilado multifocales, de posible origen inflamatorio infeccioso. Derrame pleural bilateral laminar. Ateromatosis aortocoronaria y de vasos supraaórticos.